Hallazgos: Tráquea permeable. Bronquios de lóbulo medio y lóbulos superiores se encuentran permeables. Bronquios de ambos lóbulos inferiores presentan contenido en su interior de probable origen mucoso, lo cual determina atelectasia parcial en lóbulos inferiores, mayor la izquierda, que se asocia a condensación de aspecto heterogéneo con uso de contraste endovenoso. No se observan nódulos pulmonares. Leve enfisema centrolobulillar. Pleuras y pericardio normales. Corazón de tamaño normal. Grandes vasos mediastínicos de calibre y trayecto conservado. Linfonodos mediastínicos de aspecto y tamaño normal. Linfonodos hiliares levemente aumentados de tamaño. Esqueleto torácico sin lesiones traumáticas ni infiltrativas evidentes. Placas de ateroma calcificadas en aorta, coronarias y ramas supraaórticas. Placa no calcificada en aorta descendente. Nódulo tiroideo derecho.
Impresión diagnóstica: Condensación con disminución de volumen de ambos lóbulos pulmonares inferiores, mayor a izquierda. Ateromatosis aorto-coronaria y de ramas supraaórticas. Nódulo tiroideo derecho.